Tomografía computada de tórax

Hallazgos:
Tráquea y bronquios principales permeables. No se observan imágenes de condensación. Nódulo de 2 mm en segmento anterior del lóbulo superior derecho (imagen141). Nódulo de 5 mm en el lóbulo superior izquierdo (imagen 140). Atelectasias subsegmentarias en lóbulos inferiores de predominio izquierdo. Superficies pleurales y pericardio sin alteraciones. Corazón de tamaño normal. Grandes vasos mediastínicos de trayecto y calibre normales. Múltiples linfonodos axilares y mamarios externos mayores de 10 mm, algunos forman un conglomerado de hasta 17 mm. Linfonodo subaórtico e hiliar derecho mayores de 10 mm. En el izquierdo donde se observan cambios aumentados de tamaño, aunque menores de 10 mm. Linfonodos mamarios internos a izquierda de hasta 8 mm. Numerosas lesiones óseas líticas con esclerosis asociada y que comprometen principalmente en los cuerpos vertebrales y el esternón. Aumento de volumen de mama izquierda y lesión con densidad líquida plano profundo de 72 x 53 mm, con realce de su periferia. Aumento de grosor y densidad de plano cutáneo superficial, tejido mamario izquierdo y engrosamiento difuso de músculo pectoral mayor izquierdo.

Impresión diagnóstica:
Gran lesión mamaria izquierda asociada a engrosamiento de la piel y los planos profundos que debe corresponder a la lesión neoplásica conocida. Adenopatías axilares, de la cadena mamaria izquierda, mediastínicos e hiliares bilaterales Metástasis óseas. Pequeños nódulos pulmonares inespecíficos